Informe de TC de tórax

Hallazgos:
Artefactos de movimiento. Árbol traqueo-bronquial principal permeable. Pulmones hipoinsuflados. Aumento significativo de las opacidades pulmonares en vidrio esmerilado y focos de condensación en lóbulo superior derecho e izquierdo y lóbulo medio. Engrosamiento del intersticio axial y periférico. Cambios post pleurodesis izquierdas, sin cambios significativos. Derrame pleural bilateral de leve mayor cuantía y atelectasias pasivas. Calcificaciones izquierdas sin variaciones significativas. Leve derrame pericárdico, sin cambios significativos. Corazón aumentado de tamaño. Linfonodos mediastínicos e hiliares derechos de leve mayor tamaño respecto a examen previo, de hasta 15 mm paratraqueal derecho. Grandes vasos mediastínicos sin alteraciones. Esqueleto torácico sin lesiones traumáticas ni infiltrativas evidentes. Catéter venoso central con extremo distal en vena cava superior. Sonda enteral con extremo infradiafragmático.

Impresión:
Aumento en extensión del compromiso inflamatorio-infeccioso pulmonar con mayor extensión en lóbulo superior derecho y lóbulo medio. Signos de edema intersticial. Adenopatías mediastínicas e hiliares de leve mayor tamaño. Leve aumento del derrame pleural. Leve derrame pericárdico. Resto del estudio sin cambios significativos.